TOMOGRAFÍA COMPUTADA DE TÓRAX

HALLAZGOS:
Árbol tráqueo-bronquial principal permeable. Grandes vasos mediastínicos de trayecto y calibre normal. Aorta ascendente de 28mm, descendente de 24mm y tronco arteria pulmonar de 24mm de diámetro. Pulmones sin imágenes de condensación, atelectasia lineal segmento basal posterior LID. Se observan al menos 7 nódulos pulmonares, los de mayor tamaño de 6 mm ubicados en el segmento apical del LSD y en el segmento posterior del este mismo lóbulo. Ambos aumentaron levemente de tamaño al comparar con exámenes previos hasta alcanzar 6 mm. No se observa derrame pleural. No se observa linfonodos mediastínicos aumentados de tamaño. Corazón de tamaño normal. Espondilosis dorsal.

IMPRESIÓN:
Nódulos pulmonares bilaterales estables. Leve aumento de tamaño de dos nódulos del LSD